Informe de TC de tórax
Descripción de hallazgos: Aorta torácica permeable y de calibre normal, no se observa flap de disección ni signos de sangrado activo. Placas de ateroma parcialmente calcificadas parietales en arco y aorta descendente. Troncos supraaórticos permeables. Tronco de la arteria pulmonar permeable y de calibre normal, así como sus ramas principales. Corazón aumentado de tamaño por dilatación de los ventrículos, leve derrame pericárdico. Extensas calcificaciones en arterias coronarias. Adelgazamiento hipodenso de la pared septal apical del VI, con un defecto en el septo interventricular apical de aproximadamente 20 mm. Leve derrame pleural derecho y laminar izquierdo. Atelectasia de gran parte de los lóbulos inferiores y de las regiones posteriores de los lóbulos superiores. No se observaron adenopatías. Catéteres yugulares derechos y catéter central periférico izquierdo con extremos en vena cava superior. Sonda enteral avanzada a estómago. Cánula de ECMO con extremo distal en vena cava inferior. Vía aérea principal permeable, abundantes secreciones en el lumen de la tráquea. Tubo traqueal en posición baja, a 11 mm de la carina. No se observa focos de condensación. Fracturas costales anteriores bilaterales no desplazadas.
Impresión: Cardiomegalia, con dilatación biventricular. Secuela de infarto septoapical del VI, con comunicación interventricular. Ateromatosis aortocoronaria. Leve derrame pleural y leve derrame pericárdico.